TOMOGRAFÍA COMPUTADA DE TÓRAX
HALLAZGOS: Vía aérea principal permeable. No se observan focos de condensación ni nódulos pulmonares mayores de 4 mm. No se observa derrame pleural. Grandes vasos mediastínicos de calibre conservado. Corazón de tamaño normal. Linfonodos mediastínicos de tamaño normal. Cambios post quirúrgicos esofágicos con ascenso gástrico retro-esternal al mediastino anterior, sin colecciones ni alteraciones del tejido circundante. Reservorio de quimioterapia en pared torácica anterior derecha con catéter con extremo en vena cava superior.
IMPRESIÓN: Examen sin evidencias de diseminación intratorácica.